Antecedentes clínicos de seminoma en control. Se dispone de tomografía computada del 18 de noviembre del 2017 para comparar. Hallazgos. Tráquea y bronquios de calibre normal, permeables. Pequeño traqueocele posterolateral derecho. No se han agregado lesiones nodulares pulmonares ni áreas de condensación. Cisura accesoria en el lóbulo inferior derecho, como variante anatómica. No hay evidencias de derrame pleural. Corazón de tamaño normal. Arteria pulmonar de calibre conservado. Aorta de calibre normal. No se identifica adenopatías. No se han agregado lesiones óseas destructivas. Muy pequeños nódulos tiroideos izquierdos.
Impresión: Examen sin evidencias de diseminación al tórax.